Informe de TC de tórax

Hallazgos:
Árbol tráqueo-bronquial principal permeable. Grandes vasos mediastínicos de trayecto y calibre normal. Pulmones bien insuflados. Áreas focales, parcheadas en vidrio esmerilado peribroncovasculares y parahiliares en ambos pulmones con predominio en lóbulos superiores e inferiores. Quístes enfisematosos bilaterales. Leve derrame pleural bilateral. Engrosamiento se los septos interlobulillares de predominio en ambas bases pulmonares. Linfonodos mediastínicos e hiliares bilaterales con eje menor de hasta 8 mm. Corazón de tamaño normal. Cuerpo extraño metálico en el espesor del pectoral menor izquierdo.

Impresión:
Cuerpo extraño en pared torácica izquierda. Engrosamiento del intersticio periférico asociado a derrame pleural bilateral con mayor probabilidad de origen congestivo. Áreas focales en vidrio esmerilado inespecíficas, posiblemente de etiología inflamatoria.